Tomografía computada de tórax

Hallazgos:
Árbol traqueo-bronquial principal permeable. Opacidades nodulares y foco de condensación parcialmente definidos apicales derechos. No se identifica neumotórax ni derrame pleural Grandes vasos mediastínicos de calibre y trayecto conservados. Corazón de tamaño normal. No se reconoce derrame pericárdico. No se identifican adenopatías en mediastino. Esqueleto torácico sin lesiones agresivas.

Impresión:
Pequeño foco de condensación y opacidades nodulares apicales derechas, de aspecto inflamatorio.